Informe de TC de tórax
Descripción de hallazgos: El nódulo del lóbulo medio ha sido resecado. Tampoco se observa el pequeño nódulo con calcificación central y el nódulo basal derecho. La calcificación del lóbulo superior izquierdo adyacente a la superficie mediastínica persiste sin cambios significativos. No han aparecido otros nódulos. Leve derrame pleural derecho. Grandes vasos mediastínicos y corazón sin cambios. Vía venosa en tronco braquiocefálico izquierdo. Hernia hiatal. Fractura costal derecha con signos de consolidación.